INFORME DE TC DE TÓRAX

HALLAZGOS:
Traquea y vía aérea central permeable. Persiste compromiso multifocal caracterizado por pequeñas opacidades nodulares de predominio centro-lobulillar y en lóbulos inferiores, que presenta importante regresión con respecto al estudio previo. No observo lesiones pulmonares nuevas ni lesiones cavitadas. En el mediastino el corazón y los grandes vasos son de calibre y trayecto normales, no se demostró adenopatías. En el abdomen superior no observo alteraciones significativas. No hay evidencias de derrame pleural ni derrame pericárdico.

IMPRESIÓN DIAGNÓSTICA:
Control de neumonia multifocal con importante regresión con respecto a control previo.